TC de tórax
Hallazgos: Tráquea y bronquios principales permeables. Nódulos sólidos pulmonares bilaterales de distribución aleatoria, el nódulo de mayor tamaño localizado peribroncovascular en el segmento basal posterior del lóbulo inferior izquierdo ha disminuido (antes 29 y ahora 24 mm de diámetro máximo). Los nódulos localizados en segmento medial del lóbulo medio (imagen 162), anterior del lóbulo superior derecho (148) y en el segmento basal anterior del lóbulo inferior derecho (imagen 185) han aumentado de tamaño (antes 7, 2 y 8 mm respectivamente y ahora 9, 5 y 10 mm). El resto de los nódulos se observa estables en tamaño. No se observan focos de condensación. Bandas parenquimatosas periféricas paralelas a la pleura, asociadas a discreto engrosamiento septal, sin bronquiectasias por tracción ni panal. No se observa derrame pleural ni pericárdico. Corazón de tamaño conservado. Grandes vasos mediastínicos permeables y de calibre conservado. Ateromatosis aórtica y de los vasos supraaórticos. Reservorio de quimioterapia pectoral derecho, con extremo distal localizado en vena cava superior. No se identifican linfonodos mediastínicos, hiliares ni axilares aumentados de tamaño. No se observan lesiones óseas infiltrativas. Secuelas de fracturas costales bilaterales. Acuñamiento del cuerpo vertebral T12. Tiroides aumentada de tamaño, con nódulos hipodensos bilaterales.
Impresión: Nódulos pulmonares bilaterales, de comportamiento variable, el de mayor tamaño basal izquierdo ha disminuido, otros han crecido y otros han permanecido de estables. Ateromatosis aórtica y de los vasos supraaórticos. Bocio nodular.